Descripción de hallazgos:
Árbol traqueo-bronquial principal permeable. Pulmones hipoinsuflados, sin imágenes de condensación ni nódulos. Se identifican algunas atelectasias subsegmentarias bibasales además de imágenes quísticas bibasales posteriores y anterior derecha. Pericardio sin alteraciones. Corazón aumentado de tamaño, con una válvula mitral. Se identifican placas ateromatosas aorto-coronarias y de algunos troncos supra-aórticos. No se observan linfonodos mediastínicos aumentados de tamaño. Esqueleto torácico sin lesiones traumáticas ni infiltrativas evidentes. Cambios degenerativos de columna dorsal

Impresión:
Examen sin evidencias de lesión ósea traumática. Lesiones quísticas pulmonares bibasales, inespecíficas. Cardiomegalia, valvuloplastía mitral.